Hallazgos: Tráquea y bronquios permeables. Dilatación bronquial cilíndrica y quística en lóbulo superior izquierdo, principalmente en el segmento anterior y lingular. También se observan bronquiectasias en el lóbulo inferior izquierdo que comprometen principalmente el segmento basal lateral y antero medial. Disminución de la densidad del parénquima hepático en relación a las bronquiectasias descritas. Gruesa banda lineal derecha de aspecto atelectásico en el lóbulo inferior derecho. No se observan nódulos pulmonares. Grandes vasos de configuración y calibre conservado. Corazón de tamaño normal. No se observa linfonodos hiliares o mediastínicos aumentados de tamaño. Discreto derrame derecho. Esófago de calibre normal. En los cortes abdominales destaca una colección intrahepática de 6 x 3,6 cm de diámetro, que por los antecedentes corresponde a un hematoma.
Impresión: Bronquiectasias en el lóbulo superior e inferior izquierdo, con signos de transtorno de la ventilación-perfusión a este nivel. Gruesa banda parenquimatosa atelectásica en el lóbulo inferior dereccho